TC DE TÓRAX
DESCRIPCIÓN DE HALLAZGOS: Arbol traqueo bronquial principal permeable, de calibre conservado. Masas y nódulos pulmonares sólidos de ambos lóbulos superiores, la de mayor tamaño mide 39 mm en segmento apicoposterior del LSI, con bordes lobulados, no eran evidentes en estudio previo. Opacidades en vidrio esmerilado, con retículo lobulillar y bronquiectasis por tracción, con predominio en ambas bases y en áreas subpleurales, sin evidencias de panal, sin variación. Foco de opacidad en vidrio esmerilado del segmento apical del lóbulo superior derecho, de bordes bien definidos, no visualizado en examen previo. Extenso engrosamiento nodular pleural izquierdo hacia posterior. Múltiples adenopatías mediastinicas, las mayores en localización paratraqueal inferior derecha, que miden hasta 32 mm. Grandes vasos mediastínicos de trayecto y calibre normales. Calcificaciones parietales aórticas y en las arterias coronarias. Corazón de tamaño normal, sin evidenia de derrame pericárdico. Suturas metálicas en el tejido adiposo mediastínico retroestenal. Asas de suturas de esternotomía sin evidencias de fractura. Esclerosis del primer arco costal antero lateral izquierdo, sin cambios al comparar con estudio previo.
IMPRESIÓN DIAGNÓSTICA: Aparición de masas y nódulos pulmonares sugerentes de implantes. Engrosamiento nodular de la pleura izquierda y adenopatías mediastínicas en este mismo contexto. Enfermedad pulmonar difusa estable. Ateromatosis cálcica aórtica y de las arterias coronarias. Imagen esclerótica de la segunda costilla izquierda, estable.